INFORME DE TC DE TÓRAX

HALLAZGOS:
Examen técnicamente adecuado, con buena opacificación de la arteria pulmonar y sus ramas. No se observan defectos de llene en el árbol arterial pulmonar compatibles con trombos. Tronco de la arteria pulmonar de calibre aumentado, hasta 32 mm de diámetro. Corazón de tamaño levemente aumentado, a expensas de cavidades izquierdas, con relación VD/VI < 1. Aorta de calibre normal. No se aprecian adenopatías hilares ni mesentéricas. No se observa derrame pleural ni pericárdico. Árbol traqueo-bronquial principal permeable. Pulmones regularmente insuflados, con condensaciones y atelectasia en ambos lóbulos inferiores. Esqueleto torácico sin lesiones. Cambios postquirúrgicos en la región cervical peritaqueal, con extremos de drenaje, enfisema residual, sin evidencia de colecciones.

IMPRESIÓN:
Signos de hipertensión pulmonar. Leve cardiomegalia. Focos de condensación y atelectasia en ambos lóbulos inferiores. Cambios postquirúrgicos en la región cervical anterior, sin evidencia de colecciones.